TC de tórax
Hallazgos: Árbol traqueo-bronquial principal permeable. Pulmones sin imágenes de condensación. Nódulo en vidrio esmerilado de 3 mm en el segmento apical del lóbulo superior derecho (Imagen 96). Nódulos de 2 mm en el segmento lateral del lóbulo medio y basal lateral del lóbulo inferior derecho (im 164 y 158). Nódulo solido de 2 mm en el segmento basal posterior del lóbulo inferior izquierdo, sin cambios (Imagen 237) Superficies pleurales y pericardio sin alteraciones. Corazón de tamaño normal. No hay representación de las venas yugular interna y braquiocefálica izquierdas. Restantes vasos mediastínicos de trayecto y calibre normales. No se observa linfonodos mediastínicos aumentados de tamaño. Esqueleto torácico sin lesiones traumáticas ni infiltrativas evidentes. Foco de enostosis cabeza humeral izquierda y costal derecha. Nódulo hipodenso tiroideo derecho.
Impresión diagnóstica: Pequeños nódulos pulmonares bilaterales estables. Signos de trombosis venosa crónica yugular interna y braquiocefálica izquierda.